TC DE TÓRAX
DESCRIPCIÓN DE HALLAZGOS: Examen con buena opacificación de la arteria pulmonar y sus ramas. Defectos de llene y dilatación en ramas de la arteria pulmonar lobar inferior izquierda, en ramas segmentarias basales medial, anterior y posterior del lóbulo inferior derecho, lingular y basales posterior y lateral del lóbulo inferior izquierdo y subsegmentarias apicales del lóbulo superior derecho compatibles con trombos. Tronco de la arteria pulmonar de 24 mm de diámetro. Cámaras cardiacas de tamaño conservado, con relación VD/VI menor a 1. Placas parietales aórticas calcificadas. No se observa linfonodos mediastínicos aumentados de tamaño. Superficies pleurales y pericardio sin alteraciones. Árbol tráqueo-bronquial principal permeable. No se observa focos de condensación ni nódulos de aspecto sospechoso. Opacidades en vidrio esmerilado subpleurales bi laterales, inespecíficas, pudieran ser hipoventilatorias. Esqueleto torácico sin lesiones destructivas.
IMPRESIÓN DIAGNÓSTICA: Tromboembolismo pulmonar lobar, segmentario y subsegmentario bilateral de aspecto reciente, sin signos de sobrecarga ventricular derecha. Ateromatosis aórtica.